TC de tórax

Hallazgos:
Tráquea y bronquios permeables, de calibre normal. Parénquima pulmonar de estructura conservada. Nódulo en vidrio esmerilado de 6 mm en el segmento apical del lóbulo superior derecho. No se observa derrame pleural. Grandes vasos de trayecto y calibre conservado. Corazón de tamaño normal. Pericardio sin alteraciones. Linfonodos hiliares y mediastínicos de tamaño normal. En la región cervical se observan linfonodos levemente aumentados de tamaño, asociados a una imagen nodular de 17 mm de diámetro que puede corresponder a una adenopatía o tejido tiroideo remanente.

Impresión:
Pequeño nódulo en vidrio esmerilado en el lóbulo superior derecho de naturaleza indeterminada. Linfonodos cervicales izquierdo aumentados de tamaño con un nódulo de mayor tamaño que puede corresponder a una adenopatía o remanente tiroideo.